Tomografía computada de tórax

Hallazgos:
Árbol traqueo-bronquial principal permeable. Secreciones en el lumen del bronquio fuente izquierdo y bronquio lobar superior izquierdo. Nódulo sólido espiculado periférico de 18 mm, que realza con el medio de contraste, que produce leve retracción pleural y amputación bronquiolar, ubicado en el segmento apicoposterior del lóbulo superior izquierdo (imagen 102), estable en tamaños según informe previo. Varios nódulos pulmonares menores de 4 mm bilaterales periféricos de predominio en los lóbulos superiores, posiblemente en relación con hábito tabáquico. Leve enfisema de predominio centrolobulillar bilateral. Opacidades en vidrio esmerilado subpleurales en el segmento apical del lóbulo superior derecho, inespecíficas. No se observa nódulos en superficies pleurales ni pericárdica; no se identifica derrame. Aurícula izquierda impresiona aumentada de tamaño. Calcificaciones en arterias coronarias. Grandes vasos mediastínicos de trayecto y calibre normales. Calcificaciones parietales de la aorta. No se observa adenopatías mediastínicas ni hiliares. Esqueleto torácico sin lesiones destructivas.

Impresión:
Nódulo pulmonar del lóbulo superior izquierdo sospechoso de lesión neoplásica primaria pulmonar. Enfisema pulmonar. Ateromatosis aortocoronaria. Dilatación auricular izquierda.